Hallazgos:
Catéter venoso central subclavio derecho con su extremo distal en vena cava superior. Disminución significativa del tamaño de la colección ubicada en pared torácica anterior izquierda, con disminución de las burbujas de gas y persistencia del trayecto fistuloso inmediatamente supra esternal. Las erosiones descritas en el extremo medial de la clavícula permanecen sin cambios. Ha aumentado el derrame pleural izquierdo y ha reaparecido el derrame pleural a derecha. En amos no se observan signos de loculacion. El lobulo inferior izquierdo se observa casi completamente condensacdo, probablemente por atelectásica secundaria al derrame pleural. Resto del parénquima pulmonar sin cambios. Árbol traqueo bronquial permeable.

Impresión diagnóstica:
Disminución de la colección hidroaérea de pared torácica anterior. Persisten signos compatibles con osteomielitis del extremo medial de la clavícula izquierda. Derrame pleural bilateral mayor a izquierda. Condensación probablemente atelectásica basal inferior izquierda.